Hallazgos: Árbol traqueo-bronquial principal permeable. Pulmones sin imágenes de condensación. Nódulo pulmonar de 3 mm en el segmento superior del lóbulo inferior derecho (imagen 124), sin cambios, posiblemente impactación mucosa. No se observa otros nódulos. No se observa derrame pleural ni neumotórax. Corazón de tamaño normal. No se identifica derrame pericárdico. Grandes vasos mediastínicos de trayecto y calibre conservados. No se visualiza adenopatías hiliares ni mediastínicas. Linfonodo parcialmente calcificado axilar izquierdo. No se observa lesiones óseas traumáticas ni destructivas en el esqueleto. Reservorio de quimioterapia subcutáneo pectoral derecho, con extremo de catéter en vena cava superior.
Impresión: Sin evidencia de diseminación secundaria.